TOMOGRAFÍA COMPUTADA DE TÓRAX
HALLAZGOS: Árbol traqueo-bronquial principal permeable. No se observa imágenes de condensación. Numerosos nódulos pulmonares bilaterales conocidos, sin variaciones significativas respecto a el estudio previo, por ejemplo el nódulo sólido de 8 mm en el lóbulo medio (imagen 150) y el nódulo de 6 mm del LSI (imagen 97). No se han agregado nuevos nódulos. Atelectasias subsegmentarias lineales bibasales. Superficies pleurales y pericardio sin alteraciones. Corazón de tamaño normal. Dilatación de la aorta ascendente conocida de hasta 40 mm, sin cambios. Resto de grandes vasos mediastínicos de trayecto y calibre normales. Ateromatosis cálcica aorto-coronaria. No se observa linfonodos mediastínicos aumentados de tamaño. Esqueleto torácico sin lesiones líticas. Mayor disminución de altura del cuerpo vertebral de T11 produciendo un acuñamiento anterior, que compromete el 40% del muro anterior. Ausencia de representación tras el uso de medio de contraste de la vena yugular interna derecha, con contenido de partes blandas que no expande el vaso, sin cambios.
IMPRESIÓN DIAGNÓSTICA: Nódulos pulmonares bilaterales, sin cambios relevantes respecto a estudio previo. Dilatación de la aorta ascendente, sin cambios. Ateromatosis aorto-coronaria. Signos de trombosis crónica yugular derecha, sin cambios. Fractura degenerativa del cuerpo vertebral de T11.